Informe de TC de tórax
Descripción de hallazgos: Examen técnicamente adecuado, con buena opacificación de la arteria pulmonar y sus ramas. No se observan defectos de llene en el árbol arterial pulmonar compatibles con trombos. Tronco de la arteria pulmonar de 23 mm de diámetro. Cámaras cardiacas de tamaño conservado, con relación VD/VI < 1. No se observan linfonodos mediastínicos aumentados de tamaño. No hay derrame pleural ni pericárdico. Tráquea y bronquios principales permeables. No identifico imágenes de condensación ni nódulos. Esqueleto torácico sin lesiones de aspecto agresivo.
Impresión diagnóstica: Examen sin evidencias de tromboembolismo pulmonar.